Descripción de hallazgos:
Adecuado contraste de la arteria pulmonar y sus ramas principales. No se observa defectos de llene sugerentes de trombos. Tronco de la arteria pulmonar de calibre normal, mide 25 mm. Corazón de tamaño normal, con relación VD/VI menor de 1. No se observa derrame pericárdico. Aorta torácica de calibre normal. Calcificaciones parietales en aorta ascendente. No se observa adenopatías mediastínicas, hiliares ni axilares. Vía aérea principal permeable. No se observa focos de condensación ni nódulos sospechosos. Tenues opacidades en vidrio esmerilado periféricas bibasales. No se observa derrame pleural. Esqueleto torácico sin lesiones destructivas. Calcificaciones perihumerales derechas.

Impresión:
Sin evidencias de tromboembolismo pulmonar. Vidrio esmerilado bibasal, inespecífico. Ateromatosis aórtica.